INFORME DE TC DE TÓRAX
HALLAZGOS: Árbol traqueobronquial principal permeable. No se observa condensaciones ni nódulos pulmonares mayores de 5 mm. Pequeño nódulo de 3 mm en el segmento posterior del lóbulo superior derecho, estable. Superficie pleural lisa, sin derrame. Grandes vasos mediastínicos permeables y de calibre normal. Corazón de tamaño normal, no se observa derrame pericárdico. Linfonodos hiliares y mediastínicos de tamaño normal. Esqueleto torácico sin lesiones infiltrativas.
IMPRESIÓN DIAGNÓSTICA: Sin evidencia de diseminación secundaria.